Hallazgos: Tráquea y bronquios principales permeables y de calibre normal. Bandas lineales de aspecto atelectásico subsegmentaria en el lóbulo inferior derecho. En este mismo lóbulo se observa engrosamiento de paredes bronquiales en el segmento posterior y anterior asociado a tenue aumento de densidad en vidrio esmerilado peribronquial. También se observa un pequeño foco de similares características en el segmento ántero-medial del lóbulo inferior izquierdo y segmento posterior de este mismo lóbulo. En el lóbulo superior derecho se observa un área de aumento de densidad en vidrio esmerilado de distribución peribronquial, de morfología nodular que mide 16 mm de diámetro, de contornos parcialmente delimitados asociado a broncograma aéreo y engrosamiento de paredes bronquiales. En el lóbulo superior izquierdo se observa aumento de densidad en vidrio esmerilado en el segmento ápico-posterior. Superficies pleurales normales, sin derrame. Grandes vasos de configuración y calibre conservado. Corazón de tamaño normal. No se observan linfonodos hiliares o mediastínicos aumentados de tamaño. Glándulas suprarrenales normales. Lesión focal hepática en el lóbulo derecho que capta contraste de 11 mm de diámetro y por los antecedentes previos corresponden a un hemangioma. Quiste hepático. No se observan adenopatías axilares sobre las regiones cervicales inferiores.
Impresión: Las alteraciones visibles en el parénquima pulmonar impresionan corresponder a un compromiso infeccioso, incluyendo la opacidad nodular visible en el lóbulo superior derecho. Se sugiere controlar.